Descripción de hallazgos: Examen técnicamente adecuado, con buena opacificación de la arteria pulmonar y sus ramas. No se observan defectos de llene endovasculares en el árbol arterial pulmonar compatibles con trombos. Tronco de la arteria pulmonar de 25 mm de diámetro. Relación VD/VI = 1. Grandes vasos mediastínicos permeables. Ateromatosis aórtica. Linfonodos mediastínicos de tamaño normal. Corazón de tamaño normal. Pericardio sin alteraciones. Hernia hiatal mixta (componente por deslizamiento y paraesofágico).. Superficies pleurales sin alteraciones. Árbol traqueo-bronquial principal permeable. Pulmones adecuadamente insuflados, sin imágenes de condensación ni nódulos. Esqueleto torácico sin lesiones.
Impresión: Examen sin evidencias de tromboembolismo pulmonar. Ateromatosis aórtica. Hernia hiatal mixta.